Tomografía computada de tórax

Descripción de hallazgos:
Los dos pequeños nódulos de 3 mm en el lóbulo medio, no presentan cambios. No han aparecido otros nódulos pulmonares. No se observan focos de condensación. Superficies pleurales normales, sin derrame. Grandes vasos de configuración y calibre normal. Ateromatosis aórtica y de arterias coronarias. Corazón de tamaño normal. No se observan linfonodos hiliares o mediastínicos aumentados de tamaño.

Impresión:
Pequeños nódulos pulmonares sin variaciones.